TOMOGRAFÍA COMPUTADA DE TÓRAX

DESCRIPCIÓN DE HALLAZGOS:
Examen limitado por artefacto de movimiento respiratorio. Vía aérea principal permeable. Han disminuido significativamente los focos de vidrio esmerilado visualizados en examen previo, persistiendo escasas opacidades en lóbulo medio y lóbulos superiores. Atelectasias subsegmentarias bibasales. No se observa focos de condensación. Superficies pleurales y pericárdicas sin alteraciones. No se observa derrame pleural. Corazón de tamaño normal. El tronco de la arteria pulmonar mide 32 mm y la aorta ascendente mide 31 mm. No se observan adenopatías mediastínicas. Várices esofágicas. Esqueleto torácico sin lesiones destructivas. Catéter venoso derecho con su extremo distal en vena cava superior. Persiste aumento de densidad de las partes blandas de la pared torácica inferior derecha.

IMPRESIÓN DIAGNÓSTICA:
Significativa disminución de los focos en vidrio esmerilado bilaterales. Desaparición del derrame pleural. Resto sin cambios significativos.